TC de tórax

Descripción de hallazgos:
Tráquea y bronquios principales permeables. Leve engrosamiento parietal bronquial difuso. Algunas impactaciones mucosas en la vía aérea distal. Trazas de enfisema centrolobulillar y enfisema paraseptal leve. Nódulo de 3 mm del segmento lateral del lóbulo medio (201), no se identificaron nódulos de carácter sospechoso. No se observan focos de condensación. Superficies pleurales sin alteraciones. Corazón de tamaño normal. Pericardio fino. Grandes vasos mediastínicos de trayecto y calibre normal. No se observan linfonodos aumentados de tamaño. Esqueleto tóracico sin lesiones traumáticas ni destructivas. Tiroides aumentada de tamaño, con nódulo derecho de 5 mm. Quistes hepáticos de hasta 81 mm.

Impresión diagnóstica:
Enfisema pulmonar. Pequeño nódulo pulmonar del lóbulo medio, se sugiere controlar en 12 meses. Bocio y nódulo tiroideo derecho.